Hallazgos: Árbol traqueo-bronquial principal permeable. Persiste nódulo sólido de 6 mm en segmento basal posterior del lóbulo inferior izquierdo, sin cambios con respecto a estudio previo. Atelectasia subsegmentaria basal posterior izquierda. No se observan imágenes de condensación, derrame pleural ni neumotórax. Corazón de tamaño normal. Grandes vasos mediastínicos de trayecto y calibre normales. Tronco de la arteria pulmonar mide 27 mm, Aorta ascendente de 33 mm y Aorta descendente de 27 mm. No se observan linfonodos mediastínicos aumentados de tamaño. Esqueleto torácico sin lesiones.
Impresión diagnóstica: Nódulo pulmonar LII de naturaleza indeterminada, estable con respecto a estudio previo.